DESCRIPCIÓN DE HALLAZGOS:
Árbol traqueo-bronquial principal permeable, con algunas secreciones mucosas en bronquio principal izquierdo y engrosamiento bronquial bilateral. No se observan focos de condensación ni nódulos sospechosos de malignidad. Atelectasia de segmentos basal posterior y lateral del lóbulo inferior derecho y atelectasia-condensación de prácticamente todo el lóbulo inferior izquierdo. Leve enfisema centroacinar no confluente, bilateral. Superficies pleurales y pericardio sin alteraciones. Corazón aumentado de tamaño. Calcificaciones coronarias. Grandes vasos mediastínicos de calibre conservado, con placas calcificadas en el arco aórtico y aorta descendente. Vasos supraaórticos marcadamente elongados, con algunas placas ateromatosas calcificadas. Vía venosa yugular derecho con extremo distal en vena cava superior. No se observan linfonodos mediastínicos aumentados de tamaño. Cambios postquirúrgicos de toracotomía y revascularización miocárdica. Cicatrices parenquimatosas en segmento anterior del lóbulo superior izquierdo. Clips quirúrgicos en mediastino. Secuelas de fracturas de arcos costales posteriores izquierdos.

IMPRESIÓN:
Atelectasias segmentarias en lóbulo inferior derecho y atelectasia- condensación del lóbulo inferior izquierdo, asociándose engrosamiento bronquial difuso, hallazgos no sugerentes de neumonía COVID 19 / Patron atipico .. Leve enfisema pulmonar. Ateromatosis aortocoronaria.